TC de tórax
Hallazgos: Árbol traqueo-bronquial principal permeable. Foco de condensación en segmento basal posterior del lóbulo inferior derecho. Atelectasias subsegmentarías en el lóbulo superior derecho, língula y en segmentos basales de los lóbulos inferiores. No se observa nódulos pulmonares mayores de 6 mm sospechosos. Derrame pleural bilateral leve a izquierda y laminar a derecha. No se identifica neumotórax. Leve derrame pericárdico. Corazón aumentado de tamaño a expensas de las cámaras izquierdas. ateromatosis cálcica de arterias coronarias y calcificaciones valvulares aórticas. Grandes vasos mediastínicos de trayecto y calibre normales. Ateromatosis calcificada aórtica y de vasos supraaórticos. No se observan linfonodos mediastínicos aumentados de tamaño. Esqueleto torácico sin lesiones traumáticas ni infiltrativas Marcapaso en el hemitórax izquierdo, con catéter con extremo distal en aurícula y ventrículo derechos. Cálculo de 34 mm en el fondo vesicular. Fractura de rasgo transverso de la pared posterior del cuerpo esternal y de la unión condro esternal s de la segunda costilla izquierda no desplazados
Impresión diagnóstica: Foco de condensación en el lóbulo inferior derecho que puede corresponder a foco de contusión pulmonar Atelectasias subsegmentarias. Leve derrame pleural bilateral. Leve derrame pericárdico. Cardiomegalia. Ateromatosis aórto-coronaria y de vasos supraaórticos. Colelitiasis. Fractura de rasgo transverso de la pared posterior del cuerpo esternal y de la unión condro esternal y de la segunda costilla izquierda